HALLAZGOS:
Árbol tráqueo-bronquial principal permeable. No se observa imágenes de condensación. Numerosos nódulos pulmonares bilaterales, los mayores de 10 mm en lóbulo medio y lóbulo inferior derecho. No se observa derrame pleural ni neumotórax. Grandes vasos mediastínicos de trayecto y calibre normales. Corazón de tamaño normal. Linfonodos periesofágicos de hasta 8 mm y paraaórtico inferior de 10 mm. Lesiones liticas y blásticas en cuerpos vertebrales dorsales.

IMPRESIÓN DIAGNÓSTICA:
Nódulos pulmonares bilaterales y lesiones óseas compatibles con implantes secundarios. Adenopatías mediastínicas.